Descripción de hallazgos:
Aorta torácica permeable y de calibre normal, sin flap de disección ni hematoma intramural. Troncos supraaórticos, tronco celíaco y arteria mesentérica superior permeables. Tronco arterial pulmonar y sus ramas centrales permeables y de calibre conservado. Corazón de tamaño normal. Leve derrame pericárdico, sin variaciones. No se observa derrame pleural. Persiste tejido con densidad partes blandas que rodea el bronquio principal derecho y se extiende al mediastino rodeando la carina y al LID, rodeando los ejes broncovasculares, de aproximadamente 4 mm de espesor, vascularizado, que determina leve disminución de calibre de la vía aérea. Tráquea permeable. Abundante contenido hipodenso en el bronquio intermedio, que se extiende a los bronquios del lóbulo medio y lóbulo de y lóbulo inferior derecho, los que se encuentran de pared engrosada y se asocia a algunas opacidades en vidrio esmerilado peribroncovasculares en dichos lóbulos. Leve dilatación de arterias bronquiales derechas, que se dirige al tejido antes descrito, hasta 2 mm. No se observa focos de condensación. Patrón de atenuación en mosaico pulmonar bilateral. Sin lesiones óseas destructivas. Resto sin cambios.

Impresión:
Aparición de contenido endobronquial y opacidades en vidrio esmerilado derechas, inespecíficas, que pueden ser inflamatorias o reflejar aspiración hemática debido a sangrado de la lesión de partes blandas hiliar.